Tomografía computada de tórax
Descripción de hallazgos: Árbol traqueo-bronquial principal permeable. Discreto engrosamiento de paredes bronquiales en lóbulo inferior izquierdo. Ya no es evidente el patrón de atenuación en mosaico. Nódulo calcificado en el segmento posterior del lóbulo inferior derecho (imagen 238) y nódulo sólido de 3 mm en el segmento superior del lóbulo inferior izquierdo (imagen 147), sin cambios. Atelectasias subsegmentarias en língula y lóbulo inferior izquierdo. No se observa derrame pleural. Corazón de tamaño normal. Líquido pericárdico laminar. No se observan linfonodos mediastínicos aumentados de tamaño. Lesiones escleróticas en cuerpos vertebrales T4, T8, T10, T12, L1 y L2, sin cambios respecto a estudio previo. Reservorio de quimioterapia en hemitórax superior derecho, con extremo distal en Catéter de quimioterapia en hemitórax derecho con catéter con extremo distal en vena cava superior.
Impresión: Nódulos pulmonares bilaterales sin cambios significativos. Lesiones escleróticas en cuerpos vertebrales dorsales y lumbares, compatibles con implantes secundarios, sin cambios respecto a estudio previo.